Informe de TC de tórax
Hallazgos: Árbol traqueobronquial principal permeable. No se identifican focos de condensación ni nódulos pulmonares sospechosos. Corazón de tamaño normal. Superficies pleurales y pericardio sin alteraciones. Grandes vasos mediastínicos de calibre y trayecto conservados. Linfonodos mediastínicos y axilares menores de 10 mm. Esqueleto torácico sin lesiones inflitrativas evidentes. Focos escleróticos en séptimo arco costal izquierdo, de aspecto no agresivo.
Impresión: Estudio sin hallazgos patológicos significativos.